Tomografía computada de tórax

Hallazgos:
Tráquea y bronquios principales permeables. Persiste la imagen endoluminal polipoidea en tráquea distal, con densidad de partes blandas. Se instalado un drenaje tipo pigtail pleural en el aspecto basal posteromedial del campo pulmonar izquierdo. Ha disminuido significativamente el derrame pleural izquierdo, siendo actualmente leve a moderado Leve derrame pleural derecho, sin cambios. Persiste el engrosamiento pleural difuso liso, mayor a izquierda, sin áreas nodulares categóricas. También se observa mayor expansión del pulmón izquierdo, no identificando focos de condensación ni masas en el parénquima ventilado. Bandas atelectásicas y leve engrosamiento septal en zonas adyacentes al derrame, algo mayores en base pulmonar izquierda. Opacidades pleuroparenquimatosas biapicales, que pudieran ser de origen secuelar. Leve retículo periférico subpleural bilateral. Estructuras del mediastino en línea media. Corazón de tamaño normal. Ateromatosis coronaria, aórtica y de troncos supraaórticos. Pericardio fino, sin derrame. No se identifican adenopatías mediastínicas. Linfonodo periesofágico de 9 mm. Esqueleto torácico sin lesiones agresivas evidentes. Vesícula biliar escleroatrófica y fistulizada a la región bulbo duodenal.

Impresión:
Engrosamiento pleural asociado a moderado derrame izquierdo, con drenaje in situ. Leve derrame pleural derecho, sin cambios significativos. Mejor expansión del pulmón izquierdo, no identificando masas ni nódulos sospechosos. Imagen endoluminal traqueal persistente, que impresiona corresponder a lesión polipoidea incidental. Vesícula biliar escleroatrófica y fistulizada a la región bulbo duodenal.